Descripción de hallazgos:
Vía aérea principal permeable. Múltiples focos de relleno alveolar peribronquiales en los segmentos superior e inferior del LII y basal periférica en el lóbulo inferior derecho, que no eran evidentes en estudio previo. Nódulo de 6 mm en lóbulo inferior izquierdo (imagen 221). Nódulo de 4 mm en lóbulo superior izquierdo (imagen 117). Los nódulos descritos no han variado y no se observan nuevos nódulos. Ascenso del hemidiafragma derecho. Enfisema pulmonar leve, sin cambios. Superficie pleural y pericardio sin alteraciones. Corazón de tamaño normal. Grandes vasos mediastínicos de calibre conservado. Linfonodos mediastínicos de tamaño normal. Incidentalmente se observa tiroides heterogénea y nódulo demoepidermico en cara infero-lateral de la mama izquierda. Esqueleto torácico sin lesiones destructivas.

Impresión:
Condensaciones multifocales basales nuevas, sugerente de focos neumónicos. Nódulos pulmonares estables. Resto sin cambios.